TC de tórax
Descripción de hallazgos: Vía aérea principal permeable. No se observa focos de condensación ni nódulos pulmonares mayores de 4 mm. No han aparecido nuevos nódulos pulmonares. Algunas opacidades subpleurales en el aspecto posterior de los lóbulos superiores, de aspecto atelectásico. No se identifica derrame pleural. Pericardio sin alteraciones. Grandes vasos del mediastino permeables y de calibre conservado. Corazón de tamaño normal. No se observa adenopatías mediastínicas, hiliares ni axilares. Esqueleto torácico sin lesiones de aspecto destructivo ni infiltrativo.
Impresión: Control de seminoma, sin evidencia de diseminación torácica.